TOMOGRAFÍA COMPUTADA DE TÓRAX
HALLAZGOS: Adecuado contraste de la arteria pulmonar y sus ramas, sin identificarse defectos de llene sugerentes de trombos. Tronco arterial pulmonar de calibre normal. Corazón de tamaño conservado. No se observa derrame. Aorta torácica de calibre normal. Linfonodo subaórtico levemente aumentado de tamaño, de 10 mm, inespecífico. No se identifica derrame pleural. Banda atelectásica basal derecha. Vía aérea principal permeable. Engrosamiento difuso de las paredes bronquiales. Secreciones en el bronquio fuente derecho. Moderado enfisema pulmonar, con algunas bulas de hasta 65 mm en el ápice derecho. Pequeño foco de relleno alveolar periférico en el segmento anterior del lóbulo inferior izquierdo y algunas opacidades en vidrio esmerilado en el lóbulo inferior derecho. Algunos nódulos pulmonares con distribución centrolobulillar en el segmento posterior del lóbulo superior derecho y, en menor medida, en el lóbulo inferior derecho. Pequeños nódulos pulmonares hasta 5 mm en el segmento superior del lóbulo inferior izquierdo. No se observa lesiones óseas destructivas.
IMPRESIÓN: Sin evidencias de tromboembolismo pulmonar. Foco de condensación del lóbulo superior izquierdo y vidrio esmerilado del lóbulo inferior izquierdo, posiblemente de origen inflamatorio, con algunos signos de bronquiolitis infecciosa del pulmón derecho. Moderado enfisema pulmonar.